Tomografía computada de tórax

Hallazgos:
Examen técnicamente adecuado, con buena opacificación de la arteria pulmonar y sus ramas. No se observan defectos de lleno sugerentes de trombos. Corazón de tamaño normal, con adecuada relación VD/VI menor a 1. No se observa derrame pericárdico. Tronco arteria pulmonar de calibre normal, mide 25 mm. Restantes grandes vasos mediastínicos de trayecto calibre normales. Vía aérea central permeable. No se observan focos de condensación ni nódulos sospechosos. Leve vidrio esmerilado y retículo subpleural en porciones declives de ambas bases, reflejando fenómenos hipoventilatorios. Superficies pleurales sin alteraciones. No se observa adenopatías mediastínicas, hiliares ni axilares. No se observa lesiones óseas destructivas.

Impresión:
Examen negativo para tromboembolismo pulmonar.